TC de tórax

Hallazgos:
Examen técnicamente adecuado, con buena opacificación de la arteria pulmonar y sus ramas. No se observan defectos de llene en el árbol arterial pulmonar compatibles con trombos. Tronco de arteria pulmonar mide 28 mm de diámetro. Aorta torácica de calibre conservado. Cámaras cardíaca de tamaño conservado, con relación VD/VI <1. Calcificaciones coronarias. Pericardio sin alteraciones. Adenopatías paratraqueales de hasta 11 mm. Leve derrame pleural derecho. Catéter multipropósito pleural derecho, con su extremo distal en receso costofrénico posterior. Tráquea y bronquios principales permeables. Múltiples opacidades en vidrio esmerilado que comprometen todos los lóbulos pulmonares, algunas de morfología redondeada, con mayor extensión en el LID, de distribución preferentemente periférica. Atelectasia parcial del lóbulo inferior derecho y lingular. Atelectasia subsegmentaria basal izquierda. No se observa lesiones óseas de aspecto agresivo.

Impresión:
Sin evidencia de tromboembolismo pulmonar. Opacidades bilaterales en vidrio esmerilado concordantes con neumonía multifocal. Adenopatías mediastínicas, posiblemente reactivas. Leve derrame pleural derecho. Atelectasia parcial del lóbulo inferior derecho y la língula. Ateromatosis coronaria.